Tomografía computada de tórax

Hallazgos:
Árbol traqueo-bronquial principal permeable. Leve engrosamiento bronquial difuso. Pulmones con opacidades parcheadas en vidrio esmerilado y condensaciones bilaterales de predominio periférico con predominominio de las condensaciones hacia los lóbulos inferiores. Alguna de estas opacidades en vidrio esmerilado presenta morfología redondeada. Atelectasias lineales en los lóbulos inferiores. No se identifican nódulos pulmonares mayores de 5 mm de diámetro. No se identifica derrame pleural. Pericardio sin alteraciones. Corazón de tamaño normal. Grandes vasos mediastínicos de trayecto y calibre normales. Tronco arteria pulmonar de 29 mm de diámetro. Linfonodo paratraqueal superior derecho aumentado de tamaño de hasta 12 mm y paratraqueal inferior derecho de 9 mm. Esqueleto torácico sin lesiones traumáticas ni destructivas evidentes.

Impresión diagnóstica:
Neumonía multifocal con hallazgos altamente sugerentes de neumopatía por CoVID 19. Adenopatía paratraqueal superior derecha.